TOMOGRAFÍA COMPUTADA DE TÓRAX
ANTECEDENTES: Hematoma esofágico. Control.
DESCRIPCIÓN DE HALLAZGOS: Ha disminuido la imagen de hematoma de la pared del esófago al comparar con estudio previo. También ha disminuido de imagen de sangramiento en el mediastínico de la región inferior. No se observan colecciones o aire libre. Divertículo traqueal superior sin cambios. Persiste el leve derrame pleural bilateral con aumento de su densidad, compatible con sangre en el espacio pleural, que no ha aumentado al comparar con estudio anterior. Atelectasia adyacente en el lóbulo inferior izquierdo. Corazón y grandes vasos sin cambios.